HALLAZGOS:
Tráquea y bronquios principales permeables. Parénquima pulmonar de volumen y arquitectura normal, tenues focos centrolobulillares mal delimitados en vidrio esmerilado en lóbulo inferior derecho, de aspecto inflamatorio. No observo nódulos pulmonares sospechosos. Superficies pleurales, pericardio sin alteraciones. Corazón y grandes vasos mediastino de calibre y trayecto normal, calcificación coronaria severa. Moderada calcificación de la aorta torácica. Adenopatía paratraqueal derecha y en el hilio pulmonar derecho de hasta 12 mm, posiblemente reactivas. En ventana ósea se observa esclerosis del segundo cuerpo vertebral dorsal, que sugiere estudiar dirigidamente, con cintigrafia y RM.

IMPRESIÓN DIAGNÓSTICA:
Focos de bronquiolitis en lóbulo inferior derecho. Esclerosis del segundo cuerpo vertebral dorsal, que se sugiere estudiar dirigidamente. Adenopatías mediastínicas posiblemente reactivas. Ateromatosis aortocoronaria.